Informe de TC de tórax
Hallazgos: Tráquea y bronquios principales permeables. Atelectasias bibasales subsegmentarias, mayor a derecha. Leve enfisema centrolobulillar. Sin condensaciones parenquimatosas. Nódulo subsólido de 5 mm en el segmento apicoposterior del lóbulo superior izquierdo (imagen 87), sin cambios significativos. Otro nódulo calcificado de 2 mm en lóbulo superior derecho (imagen 110). No se identifican nuevas imágenes nodulares. Pleura y pericardio sin alteraciones. Corazón de tamaño normal. Grandes vasos mediastínicos de calibre y trayecto normales. Linfonodos mediastínicos e hiliares de tamaño normal. No se observa lesiones óseas destructivas. Reservorio en hemitórax derecho con catéter con extremo distal en aurícula derecha.
Impresión: Nódulo del lóbulo superior derecho, sin cambios significativos. Leve enfisema centrolobulillar, sin cambios.